Informe de TC de tórax
Descripción de hallazgos: Árbol traqueo-bronquial principal permeable. Focos de vidrio esmerilado asociado a engrosamiento septal liso, con patrón en "empedrado" que comprometen todos los lóbulos pulmonares, de distribución predominantemente periférica y bibasal. Se observa también un pequeño foco de condensación en el segmento basal posterior del LID. No se identifican nódulos pulmonares sospechosos. Superficies pleurales y pericardio sin alteraciones. Corazón de tamaño normal. El tronco de la arteria pulmonar mide 33 mm de diámetro. El resto de los vasos mediastínicos son de trayecto y calibre normales. No se observan linfonodos mediastínicos mayores de 10 mm. Pequeña hernia hiatal. Esqueleto torácico sin lesiones de aspecto agresivo.
Impresión: Hallazgos altamente sospechosos de neumonía por COVID 19. Aumento del diámetro del tronco de la arteria pulmonar. Pequeña hernia hiatal.